Hallazgos: Examen técnicamente adecuado, con buena opacificación de la arteria pulmonar y sus ramas. Defectos de llene de ramas segmentarias de la arteria pulmonar para el segmento basal posterior izquierdo y para la língula, compatibles con trombos. No se observan imágenes parenquimatosas sugerentes de infarto-hemorragia. Tronco de la arteria pulmonar de 22 mm de diámetro. Cámaras cardiacas de tamaño conservado, con relación VD/VI < 1. Grandes vasos mediastínicos sin alteraciones. Linfonodos mediastínicos e hiliares sin cambios significativos. Leve derrame pleural izquierdo. Ha regresado el derrame pleural derecho. Moderado a severo derrame pericárdico, de menor cuantía. Bronquios segmentarios para el lóbulo inferior izquierdo presentan contenido con densidad de partes blandas. Restante árbol traqueo-bronquial principal permeable. Traqueostomía bien situada. Condensación parcial del lóbulo inferior izquierdo sin cambios significativos. Atelectasias subsegmentarias bibasales Secuelas de fracturas costales bilaterales y de cuerpos vertebrales. Sonda enteral con extremo distal infradiafragmático. Barras y tornillos de osteosíntesis en columna dorsal, sin variaciones significativas. Catéter venoso central braquial derecho con extremo distal en vena cava superior.
Impresión diagnóstica: Hallazgos compatibles con tromboembolismo pulmonar agudo de ramas de la arteria pulmonar para el segmento basal posterior izquierdo y para la língula, sin signos de sobrecarga del VD. Ha regresado el derrame pleural derecho. Leve disminución del derrame pericárdico. Restantes alteraciones previamente descritas sin cambios relevantes que consignar.